Descripción de hallazgos: Tubo traqueal con extremo distal insinuado bronquio fuente derecho. Árbol traqueo-bronquial principal permeable. No han aparecido imágenes de condensación. Persiste la atelectasia completa del lóbulo inferior derecho. Leve aumento de las atelectasias parciales del lóbulo inferior izquierdo y lóbulo medio. Significativa disminución de derrame pleural derecho, actualmente solo laminar, con catéter pleural tipo pigtail posicionado en el aspecto posterolateral de la base pulmonar derecha. Persiste el leve derrame pleural izquierdo, que en control actual impresionan de mayor cuantía y con densidad cercana al agua. No se identifica signos categóricos de organización. Corazón de tamaño normal. Pericardio sin alteraciones. Grandes vasos mediastínicos de calibre normal. No se observa adenopatías mediastínicas ni axilares. Sonda enteral avanzada al abdomen. Resto del estudio sin cambios.
Impresión: Significativa resolución del derrame pleural derecho. Derrame pleural izquierdo, de mayor cuantía. Persistencia de las atelectasias de lóbulos inferiores y del lóbulo medio.